TC de tórax

Descripción de hallazgos:
Árbol traqueobronquial principal permeable. Pulmones sin imágenes de condensación. Bandas atelectásicas lineales subsegmentarias de predominio bibasal. Escaso enfisema centrolobulillar bilateral. Nódulos pulmonares bilaterales calcificados de hasta 3 mm (imagen 82 y 164). Pleura y pericardio sin alteraciones. Corazón de tamaño normal. Grandes vasos mediastínicos sin alteraciones. No se observan adenopatías mediastínicas. Esqueleto torácico sin evidencia de lesiones destructivas. Pequeña lesión ovalada bien definida de aspecto no agresivo en el cuerpo vertebral de D9 con una densidad de hasta 1200 UH aproximadamente compatible con un foco de enostosis.

Impresión:
Examen sin hallazgos de diseminación secundaria. Escasas atelectasias subsegmentarias de predominio bibasal.